Tomografía computada de tórax
Hallazgos: Examen técnicamente adecuado, con buena opacificación de la arteria pulmonar y sus ramas. No se observa defectos de llene en el árbol arterial pulmonar compatibles con trombos. Tronco de la arteria pulmonar de 26 mm de diámetro. Cámaras cardiacas de tamaño conservado, con relación VD/VI < 1. Ateromatosis aórtica, con placas calcificadas y no calcificadas y de las arterias coronarias. No se observan linfonodos mediastínicos aumentados de tamaño. No se observa derrame pleural ni pericardico. Árbol traqueo-bronquial principal permeable. Pulmones adecuadamente insuflados, sin imágenes de condensación ni nódulos. Esqueleto torácico sin lesiones.
Impresión: Sin evidencias de tromboembolismo pulmonar. Ateromatosis aortica y de las arterias coronarias.